TOMOGRAFÍA COMPUTADA DE TÓRAX
HALLAZGOS: No hay adenopatías mediastínicas, hiliares, axilares ni supraclaviculares. Tráquea, vía aérea central permeable. No observo nódulos ni masas pulmonares. Reservorio de quimioterapia con extremo distal a nivel de la vena cava superior. No se demostró lesiones óseas.
IMPRESIÓN: Sin evidencias de diseminación torácica de primario conocido.